TC de tórax
Hallazgos: Neumotórax izquierdo, de leve cuantía, cuyo espesor en promedio alcanza 2 a 2.5 cm, de distribución homogénea en la cavidad pleural, asociado a leve derrame. No determina desplazamiento de estructuras mediastínicas. El pulmón izquierdo muestra algnas bandas atelectásicas en los segmentos basales posterior y medial del lóbulo inferior izquierdo y segmento superior de este mismo lóbulo. El resto de los segmentos pulmonares se encuentra adecuadamente expandido. Se observa dos bulas que protruyen en la superficie pleural, miden en conjunto 2.5 cm, se ubican en el ápice del segmento apico posterior y una bula subpleural de forma irregular de 1.6 cm en el aspecto posterior de este mismo segmento. No observo imágenes de fístula pleural. No observo engrosamiento de la superficie pleural. A derecha no se observa derrame pleural ni neumotórax, tampoco opacidades pulmonares. Hay un nódulo no calcificado con densidad de partes blandas en el segmento basal lateral del lóbulo inferior izquierdo que mide 5 mm. Grandes vasos mediastínicos de calibre y trayecto normal. No observo adenopatías mediastínicas. Corazón de aspecto normal. No hay derrame pericárdico. Se observa un tubo pleural ingresando por la pared torácica inferior izquierda, con su extremo distal dirigido hacia el vértice, hay leve enfise de las partes blandas del hemitorax izquierdo en relación a su trayecto y hacia cefálico.
Impresión diagnóstica: Hidroneumotórax izquierdo de moderada cuantía (30% aproximadamente) sin signos de estar a tensión. Reexpansión parcial del campo pulmonar izquierdo, atelectasias segmentarias basales. Bulas subpleurales en segmento apico posterior del lóbulo superior izquierdo. Nódulo pulmonar de aspecto indeterminado en lóbulo inferior izquierdo.